HALLAZGOS: Tráquea y bronquios principales permeables. Traqueocele posterolateral derecho, de 10 mm. Mucosidades impactadas en la tráquea. Atelectasia en el segmento basal posterior del lóbulo inferior izquierdo. Nodulillos centrolobulillares en el segmento lateral del lóbulo medio. atelectasias subsegmentarias en la língula a y ápice pulmonar izquierdo. Superficie pleural y pericárdica sin alteraciones. Corazón levemente aumentado de tamaño. Grandes vasos mediastínicos de trayecto calibre normales. No se identifican linfonodos mediastínicos aumentado de tamaño. Esqueleto torácico sin lesiones.
IMPRESIÓN: Atelectasia del segmento basal posterior del lóbulo inferior izquierdo. Nodulillos centrolobulillares en el lóbulo medio y lóbulo superior derecho, de aspecto inflamatorio-infeccioso. Corazón aumentado de tamaño. Traqueocele, no complicado.